TOMOGRAFÍA COMPUTADA DE TÓRAX
HALLAZGOS: Tubo traqueal bien posicionado. Tráquea y bronquios principales permeables, con oclusión con material hipodenso del bronquio del lóbulo inferior derecho, que en estudio previo se encontraba permeable. Persiste consolidación lobar del lóbulo inferior derecho, con múltiples zonas de licuefacción y cavitación en su espesor, sin variación significativa respecto al estudio previo. Focos más pequeños de relleno alveolar en el lóbulo superior derecho y el vértice pulmonar derecho, sin variación. Nódulo periférico cavitario del lóbulo medio, de 10 mm, con mayor componente sólido con respecto a estudio precedente. Atelectasia pasiva con bronquios permeables de los segmentos basales del lóbulo inferior izquierdo. Moderado enfisema de distribución preferente centrolobulillar y predominio lóbulos superiores. Leve derrame pleural bilateral. No observo realce de las hojas pleurales ni se evidencian encapsulamiento categórico de este. Corazón de tamaño normal, sin derrame pericárdico. Ateromatosis del arco aórtico con placas de superficie regular. Arteria pulmonar de calibre normal, permeable hasta sus ramas segmentarias. Linfoadenopatías subcarinales de 20 mm. Y en el hilio pulmonar derecho de hasta 15 mm. En imagen de abdomen superior se observa leve ascitis. Sonda enteral por esófago torácico con extremo distal dirigido abdomen superior. Vía venosa yugular derecha con extremo en vena cava superior.
IMPRESIÓN: Neumonía necrotizante extensa del lóbulo inferior derecho y pequeño foco de lóbulo superior derecho, sin variación significativa. Oclusión por material mucoso del bronquio lobar inferior derecho. Leve derrame pleural bilateral. Atelectasia pasiva de lóbulo inferior izquierdo. Resto sin variación.